INFORME DE TC DE TÓRAX

ANTECEDENTES:
Candidemia en tratamiento. Derrame pleural. Instalación de pig-tail izquierdo.

HALLAZGOS:
Tráquea y bronquios: permeables y de calibre conservado. Parénquima: disminución de los extensos focos de vidrio esmerilado bilateral y evolución de algunos a lesiones nodulares de condensación bilaterales, la mayor de ellas en la periferia del lóbulo superior izquierdo de 19 mm. Engrosamiento septal bilateral leve y bandas atelectásicas bilaterales. Pleura: catéter de drenaje pleural basal izquierdo. Se ha resuelto el derrame pleural izquierdo. Derrame pleural derecho marginal. No hay evidencia de neumotórax. Aorta torácica y arteria pulmonar de calibre conservado. Pequeño trombo periférico en el tronco venoso braquiocefálico derecho que se insinúa en el origen de la vena cava. Corazón normal. Mínimo derrame pericárdico. Ganglios mediastínicos de menor tamaño que en estudio anterior. Esófago: sonda enteral. Estructura ósea: sin lesiones. Pared torácica: sin hallazgos significativos.

IMPRESIÓN:
Disminución de los focos de condensación y vidrio esmerilado bilaterales con evolución de algunos de ellos a focos de condensación nodulares concordante con el antecedente de infección por hongos. Resolución casi completa del derrame pleural bilateral. Disminución de tamaño de las adenopatías mediastínicas. Trombo periférico en el tronco venoso braquiocefálico derecho.